TC de tórax
Descripción de hallazgos: Examen técnicamente adecuado, con buena opacificación de la arteria pulmonar y sus ramas derechas, no se observa defectos de llene compatibles con trombos. Flujo enlentecido hacia el pulmón izquierdo, sin trombos. El tronco de la arteria pulmonar mide 34 mm de diámetro. Relación VD/VI < 1. Leve dilatación de la aurícula izquierda. El resto de los vasos mediastínicos son de calibre normal. Leve ateromatosis cálcica aórtica. Adenopatías paratraqueales inferiores derechas, izquierdas y subcarinales de hasta 15 mm, sin cambios. Superficies pleurales y pericardio sin alteraciones. Árbol traqueo-bronquial principal permeable. Secreciones traqueales. Bronquiectasias varicosas en todos los segmentos del LSD, cilíndricas y varicosas más pequeñas en lóbulo medio y lóbulo inferior derecho y bronquiectasias varicosas y quísticas que comprometen todos pulmón izquierdo, que se encuentra completamente reemplazado por estas bronquiectasias y disminuido de volumen. También hay disminución de volumen de los lóbulos superior e inferior derecho e hiperinsuflación compensatoria del lóbulo medio. El pulmón derecho presenta atenuación en mosaico, con disminución del calibre de los vasos en las áreas hipodensas. Engrosamiento pleuroparenquimatoso apical derecho. Se mantienen de similar extensión y densidad las opacidades en vidrio esmerilado y focos de condensación pulmonares derechos. Esqueleto torácico sin lesiones de aspecto agresivo. Dilatación de arterias bronquiales hasta 4,6 mm y colaterales venosas en el pulmón izquierdo.
Impresión: Examen sin evidencia de tromboembolismo pulmonar. Similar extensión y densidad del compromiso pulmonar derecho multifocal. Atelectasia cicatricial del pulmón izquierdo y atelectasias cicatriciales parciales pulmonares derechas. Algunos signos de bronquiolitis constrictiva a derecha. Adenopatías mediastínicas.